Hallazgos:
Tráquea y bronquios principales permeables. Escasas secreciones traqueales. Engrosamiento bronquial y bronquiectasias quísticas aisladas en el lóbulo inferior izquierdo. Persiste la imagen de disminución de calibre en el bronquio para los segmentos basales del LID y el bronquio del segmento superior. La condensación relacionada es de leve mayor tamaño. Han aparecido tres lesiones redondeadas de condensación, subpleurales y excavadas en el segmento lateral del lóbulo medio de hasta 29 mm. Nódulos centrolobulillares en la língula asociados a pequeño nódulo excavado de 6 mm. Pequeño foco de condensación en el LII adyacente a la aorta ascendente. Moderado derrame pleural derecho con atelectasia pasiva del LID. Presenta un contorno convexo en la región inferior lo que sugiere algún grado de tabicación. Corazón de tamaño normal. Derrame pericárdico laminar. Grandes vasos mediastínicos de trayecto y calibre normal. Catéter venoso central de inserción periférica derecho en vena cava superior. No se observan linfonodos aumentados de tamaño. Hernia diafragmática derecha sin signos de complicación. Esqueleto tóracico sin lesiones traumáticas ni destructivas. Hernia de morgani. Ha aparecido una lesión nodular en la cola de páncreas de 27 mm, homogénea y parcialmente delimitada. Leve neumoperitoneo.

Impresión:
Focos de condensación excavados en el lóbulo medio y signos de bronquiolitis infecciosa izquierda. Moderado derrame pleural derecho con signos incipientes de loculación. Condensación del LID de leve mayor tamaño asociado a estenosis bronquial, sospechoso de una neoplasia. Neumoperitoneo. Lesión nodular de la cola de páncreas.